TC de tórax
Hallazgos: Examen limitado por artefacto de movimiento. Aorta permeable y de trayecto conservado. No se observa imágenes murales espontáneamente hiperdensas ni flap de disección. La aorta presenta los siguientes diámetros: · Plano valvular: 40 mm. · Región sinusal: 51 mm. · Unión sinotubular: 40 mm. · Aorta ascendente: 38 mm. · Istmo: 36 mm. · Aorta descendente: 27 mm. Tronco de la arteria pulmonar mide 29 mm. No se observa imágenes sugerentes de tromboembolismo pulmonar. Ventrículo izquierdo aumentado de tamaño, mide aproximadamente 64 mm de diámetro. No se observa linfonodos mediastínicos aumentados de tamaño. Vía aérea central permeable. No se identifica imágenes de condensación. Nódulo de 5 mm del segmento posterior del LSD. No se observa derrame pleural ni neumotórax. Imágenes focales hepáticas en el lóbulo izquierdo de hasta 5 mm de aspecto quístico.
Impresión: Dilatación moderada de la aorta ascendente de predominio en porción sinusal. Aumento de tamaño del ventrículo izquierdo. Nodulo pulmonar de aspecto indeterminado.